TC de tórax
Descripción de hallazgos: Vía aérea central permeable. Impactaciones mucosas en la vía aérea distal de los lóbulos superiores y lóbulo medio. Bronquiectasias cilíndricas aisladas en el lóbulo medio. No se observa nódulos pulmonares sospechosos. Nódulos alargados calcificados en el lóbulo superior izquierdo, impresionan en el lumen bronquiolar, posiblemente correspondan a broncoceles. Tenues densidades en vidrio esmerilado peribronquiolares periféricas en los lóbulos superiores, menores de 5 mm. No se observa derrame pleural ni neumotórax. Grandes vasos mediastínicos permeables y de calibre conservado. Corazón de tamaño normal. No se observa derrame pericárdico. Linfonodos mediastínicos de tamaño normal, uno subcarinal calcificado. Linfonodos axilares izquierdos de hasta 13 mm. No se visualiza el lóbulo tiroideo derecho, el lóbulo tiroideo izquierdo es heterogéneo, pequeño. Prótesis humeral derecha, que produce artefacto por endurecimiento del haz, que degrada la calidad de imagen. Secuelas de fracturas costales a izquierda. Hemangiomas vertebrales.
Impresión: Bronquiectasias en lóbulo medio y algunos signos inflamatorios de la vía aérea pequeña. Pequeñas adenopatías axilares izquierdas, inespecíficas.